HALLAZGOS: Árbol tráqueo-bronquial principal permeable. Enfisema centrolobulillar leve con predominio en lóbulos superiores. Pulmones bien insuflados, sin imágenes de condensación ni nódulos mayores de 3 mm. No se observa derrame pleural. Linfonodos subcarinales e hiliares derechos con calcificaciones. No se observa linfonodos mediastínicos aumentados de tamaño. Grandes vasos mediastínicos de trayecto y calibre normal. Corazón de tamaño normal. Calcificaciones de las arterias coronarias.
IMPRESIÓN: Enfisema leve. Ateromatosis de las arterias coronarias.